TC de tórax

Hallazgos:
Árbol traqueo-bronquial principal permeable. Pulmones adecuadamente insuflados, sin imágenes de condensación ni nódulos sospechosos. Se identifican algunas pequeñas opacidades en vidrio esmerilado en el lóbulo superior derecho, de contornos parcialmente limitados, de 10 mm de diámetro aproximadamente, asociado a leve engrosamiento y dilatación bronquial. No se observa componente sólido. Leve reticulado basal subpleural bilateral. No se observa derrame pleural. Corazón de tamaño normal. Pericardio sin alteraciones. Ateromatosis de arterias coronarias. Grandes vasos mediastínicos de trayecto y calibre normales. No se observan linfonodos mediastínicos aumentados de tamaño. Esqueleto torácico sin lesiones traumáticas ni infiltrativas evidentes. Espondilosis dorsal.

Impresión diagnóstica:
Control de cáncer gástrico operado, sin evidencia de diseminación intratorácica de su patología conocida. Pequeñas opacidades en vidrio esmerilado del lóbulo superior derecho, inespecíficas, posiblemente inflamatorias.